TC de tórax

Descripción de hallazgos:
Marcada disminución de la densidad y extensión de las condensaciones y opacidades en vidrio esmerilado que eran visibles en el estudio previo. Actualmente persisten como tenues focos de vidrio esmerilado bilaterales. Nódulos sólidos del segmento superior del lóbulo inferior derecho y del segmento basal lateral del lóbulo inferior izquierdo, de 4 mm y 8 mm, respectivamente. Finas bandas atelectásicas bibasales. Tráquea y bronquios principales permeables. Superficies pleurales sin alteraciones. Corazón de tamaño normal. Pericardio fino. Grandes vasos mediastínicos de trayecto y calibre normal. No se observan linfonodos aumentados de tamaño. Esqueleto tóracico sin lesiones traumáticas ni destructivas.

Impresión:
Resolución casi total de las condensaciones y opacidades en vidrio esmerilado. Tenue vidrio esmerilado residual bilateral. Pequeños nódulos pulmonares inespecíficos.